Informe de TC de tórax
Descripción de hallazgos: Árbol tráqueo bronquial principal permeable. Nódulo calcificado del segmento apical del lóbulo superior derecho, de 5 mm, rodeado por enfisema paraseptal adyacente. No se observan imágenes de condensación ni nódulos sospechosos. Leve enfisema centrolobulillar principalmente en bases pulmonares Bandas atelectásicas subsegmentarias basales y del LM y tenue patrón reticular en lóbulos inferiores, posiblemente secundario a hipoinsuflación. Superficies pleurales y pericardio sin alteraciones. Corazón de tamaño levemente aumentado, con leve aumento del diámetro del VD. Grandes vasos mediastínicos de calibre y trayecto conservado. Placas ateromatosas calcificadas de pared aórtica y vasos supra aórticos. No se observan linfonodos mediastínicos aumentados de tamaño. Linfonodos calcificados hiliares y para traqueales derechos. Nódulo mamario derecho ovoídeo, bien delimitado, de 19 mm y nódulo mamario izquierdo redondeado de 7 mm. Pequeña hernia hiatal.
Impresión: Nódulos mamarios bilaterales. Enfisema pulmonar leve. Ateromatosis aórtica y de vaso supra aórticos. Pequeña hernia hiatal.